Informe de TC de tórax
Hallazgos: Tráquea permeable. Desde su tercio medio, su lumen se encuentra ocupado parcialmente por contenido hipodenso, el que se extiende hacia el bronquio fuente derecho, ocluyéndolo completamente, determinando así atelectasia global del pulmón derecho. El bronquio fuente izquierdo, así como los bronquios lobares y segmentarios de este lado se encuentran permeables. Pulmón izquierdo disminuido de volumen, sin focos de condensación. Atelectasias subsegmentarias izquierdas. No se observa derrame pleural ni neumotórax. Grandes vasos mediastínicos de trayecto y calibre normales. Corazón de tamaño normal. No se observa linfonodos mediastínicos mayores de 10 mm. Neumoperitoneo. No se observan lesiones óseas destructivas.
Impresión diagnóstica: Atelectasia global del pulmón derecho con obstrucción del bronquio fuente ipsilateral. Neumoperitoneo.